Informe de TC de tórax

Hallazgos:
Árbol traqueo-bronquial principal permeable. No se observa focos de condensación ni nódulos sospechosos. Trazas de enfisema centrolobulillar. No se observa derrame pleural. Corazón aumentada de tamaño a expensas de ventrículo izquierdo. Pericardio sin alteraciones. Dilatación de la aorta ascendente hasta 51 mm. Escasas placas ateromatosas calcificadas en aorta descendente. No se observa placas calcificadas en la aorta ascendente tubular. El resto de los grandes vasos mediastínicos de trayecto y calibre normales. No se observa adenopatías mediastínicas. Esqueleto torácico sin evidencia de lesiones traumáticas ni destructivas. La distancia mínima entre el pericardio y la tabla interna del esternón es de 3,7 mm, medido a nivel del cuerpo distal.

Impresión:
Aneurisma de aorta ascendente. Dilatación del VI. Mínimo enfisema pulmonar.